TC de tórax
Hallazgos: El engrosamiento parietal del esófago ha aumentado discretamente al comparar con estudio anterior. La prótesis se encuentra bien situada sin signos de migración. Adenopatías perilesionales sin variaciones. Grandes vasos y corazón sin cambios. Nódulos pulmonares bilaterales sin cambios significativos al comparar con estudio anterior.